Hallazgos:
Árbol traqueo-bronquial principal permeable. No se identifican imágenes de condensación. Pequeño nódulo sólido de 3mm en el segmento lateral del lóbulo medio (imagen 127). No se observan otros nódulos pulmonares mayores de 3 mm. Pequeño granuloma calcificado basal derecho de 3 mm, benigno. Grandes vasos mediastínicos de calibre y trayecto conservados, permeables. Superficies pleurales y pericardio sin alteraciones. Corazón de tamaño normal. No identifico adenopatías mediastínicas, hiliares ni axilares. Tampoco se observan adenopatías en relación las cadenas mamarias internas. Esqueleto torácico sin lesiones de aspecto infiltrativo evidentes. Cambios post mastectomía, con prótesis mamaria bilateral. Reservorio de quimioterapia en región pectoral izquierda, con extremo distal del catéter en vena cava superior.

Impresión:
Pequeño nódulo pulmonar, indeterminado.